Hallazgos: Examen con artefacto de movimiento principalmente en bases pulmonares, lo que limita la interpretación de las imágenes. Árbol tráqueo-bronquial principal permeable. Foco de condensación con broncograma mucoso de los segmentos basales del LII, asociado a signos de disminución de volumen. Engrosamiento de intersticio axial y periférico de ambas bases pulmonares asociado a tenues opacidades en vidrio esmerilado, en posiciones de declive que pueden estar en el contexto de congestión pulmonar. Nódulos calcificados de LII de aspecto benigno. Derrame pleural laminar basal izquierdo. Pericardio sin alteraciones. Corazón de tamaño aumentado. Dispositivo de marcapasos en tejido subcutáneo del hemitórax superior izquierdo y electrodos con extremos distales en AD y VD. Grandes vasos mediastínicos de trayecto conservado. Aorta ascendente mide 42 mm en su diámetro mayor y tronco de arteria pulmonar mide 25 mm. Placas ateromatosas de arco aórtico calcificadas. Linfonodos calcificados de hilio derecho. No se observan linfonodos aumentados de tamaño en el mediastino. Adenopatías en hilio pulmonar izquierdo, de hasta 11 mm, no confluentes. No se observan lesiones óseas destructivas en el esqueleto torácico.
Impresión: Foco de condensación del LII , asociado a adenopatías regionales y mínimo derrame, compatible con neumonía. Tenue patrón en vidrio esmerilado y engrosamiento septal sugerentes de congestión pulmonar. Cardiomegalia. Ateromatosis aórtica.